Informe de TC de tórax
Hallazgos: Vía aérea central permeable. No se observa foco de condensación. Tenues opacidades en vidrio esmerilado en ambos lóbulos superiores de leve menor cuantía que en examen anterior. Algunas opacidades en vidrio esmerilado peribronquiales inespecíficas. Bandas atelectásicas en los lóbulos inferiores. Se ha hecho evidente la presencia de pequeños nódulos pulmonares bilaterales no mayores de 5 mm no agrupados. Bandas atelectásicas subsegmentarias basales bilaterales. No se observa derrame pleural ni neumotórax. Grandes vasos mediastínicos de trayecto y calibre normales. Cámaras cardiacas de tamaño normal. No se observan linfonodos hiliares y mediastínicos mayores de 10 mm.
Impresión: Opacidades en vidrio esmerilado inespecíficas bilaterales. Pequeños nódulos de naturaleza indeterminada. Bandas atelectásicas en lóbulos inferiores.